Informe de TC de tórax
Descripción de hallazgos: Árbol traqueo-bronquial principal permeable. Impactaciones mucosas en la vía aérea periférica. Trazas de enfisema centrolobulillar y leve enfisema paraseptal. Mínimo retículo periférico bilateral. Algunos pequeños nódulos pulmonares calcificados bilaterales benignos. No se observa nódulos de carácter sospechoso. Sin imágenes de condensación. Superficies pleurales y pericardio sin alteraciones. Corazón de tamaño conservado. Grandes vasos mediastínicos de trayecto y calibre normales. Linfonodos mediastínicos de tamaño conservado. Linfonodo hiliar derecho calcificado No se identifica lesiones óseas destructivas. Calcificación del ligamento longitudinal anterior de la columna dorsal asociado a aumento de la cifosis dorsal. Acentuados cambios de aspecto degenerativo en la articulación glenohumeral derecha. Pequeña hernia hiatal por deslizamiento. Cálculos calcificados en el lumen vesicular. Nódulos renales bilaterales, posiblemente quísticos.
Impresión diagnóstica: Enfisema pulmonar leve. Mínimo retículo bilateral, que puede corresponder a enfermedad pulmonar intersticial leve. Colelitiasis. Ateromatosis aórtica. Pequeña hernia hiatal.